Informe de TC de tórax

Hallazgos:
Vía aérea principal permeable. No se observa imágenes de condensación. Dos nódulos de 2 mm en el segmento superior del lóbulo inferior derecho y otro de 2 mm en el segmento basal lateral del lóbulo inferior izquierdo. No se observa derrame pleural ni neumotórax. Grandes vasos mediastínicos de trayecto y calibre normales. Corazón de tamaño normal. Calcificaciones en arterias coronarias. No se observa linfonodos mediastínicos mayores de 10 mm.

Impresión:
Pequeños nódulos pulmonares bilaterales de naturaleza indeterminada. Ateromatosis cálcica de arterias coronarias.